Hallazgos: Disnea en estudio, sospecha de tromboembolismo pulmonar versus insuficiencia cardíaca congestiva descompensada. Hallazgos. Adecuado contraste de la arteria pulmonar y sus ramas, no se observa defectos de llenado que sugieran trombos. El tronco de la arteria pulmonar es de calibre normal, mide 29 mm. Corazón de tamaño normal, no se observa derrame pericárdico. Aorta torácica con dilatación de la porción ascendente hasta 46 mm y algunas calcificaciones parietales. No se observa derrame pleural, tampoco adenopatías. Vía aérea principal permeable. No se observa focos de condensación ni nódulos pulmonares de carácter sospechoso. Banda atelectásica en la língula. Cambios de aspecto postquirúrgico en la mama y región axilar izquierdas, con enfisema de partes blandas asociado. Adenopatía retropectoral izquierda de 11 mm. Reservorio de quimioterapia subcutáneo pectoral derecho, con extremo de catéter en vena cava superior. Sin lesiones óseas de carácter infiltrativo. Algunos divertículos en la porción visible del colon, sin signos de complicación.
Impresión: Sin evidencia tromboembolismo pulmonar. Dilatación de aorta ascendente. Ateromatosis aórtica. Adenopatía retropectoral izquierda.